TC de tórax
Descripción de hallazgos: En el presente control se observa mayor compromiso inflamatorio del tejido adiposo mediastínico, actualmente desde los vasos supra-aórticos (antes desde el cayado) hacia distal, persistiendo un área de paredes definidas en el tercio distal y posterior, peri esofágico y peri-aórtico, de leve menor tamaño (58 x 20 mm en el plano axial). Se ha instalado tubo de pleurostomía derecho, ingresando por el cuarto espacio intercostal y con su extremo en el ápice derecho. Otro tubo en el séptimo espacio intercostal con su extremo en el receso pericardio-frénico anterior derecho, yuxtadiafragmático. Enfisema de partes blandas en pared torácica y brazo derechos. Derrame pleural bilateral, de contornos lobulados, con signos de tabicación, leve a derecha y moderado a izquierda, donde presenta componente cisural. Catéter de drenaje pigtail en hemitórax izquierdo, ingresa por el noveno espacio intercostal, bien situado en el espesor del derrame. Han aparecido opacidades en vidrio esmerilado en el LSI y LII. Nódulos del LM sin cambios. No se observa focos de condensación. Leve derrame pericardico, sin cambios. Mínimo neumotórax apical derecho. Linfonodos mediastínicos paraesofágicos, subaorticos y subcarinales, de hasta 11 mm. Linfonodo hiliar derecho de 10 mm. Catéter venoso yugular derecho con extremo en VCS. Resto sin cambios que consignar.
Impresión: Extenso compromiso inflamatorio mediastínico, con una colección más definida periesofágica-periáortica, de leve menor tamaño. Derrame pleural bilateral, leve a derecha y moderado a izquierda, loculado. Adenopatías mediastínicas, de leve mayor tamaño. Leve derrame pericárdico, sin cambios. Opacidades en vidrio esmerilado izquierdas, posiblemente inflamatorias. Nódulos pulmonares derechos, de naturaleza indeterminada, sin cambios.